TC de tórax
Descripción de hallazgos: Desgarro medio intimal con amplio punto de entrada (2 cm) en arco aortico distal, extendiendose hasta la bifurcación ilíaca. El falso lumen se prolonga hacia arteria ilíaca primitiva derecha. Se observa punto de reentrada a nivel de la arteria renal derecha. Trombosis parcial del falso lumen en el segmento toracoabdominal. La arteria vertebral izquierda, tronco celíaco, arteria mesentérica superior e inferior, y ambas arterias renales nacen del lumen verdadero. Probable oclusión dinámica de la arteria renal derecha con retardo de la perfusión de este riñón. Raíz aórtica y aorta ascendente de calibre normal. Arco aortico: 37 mm Istmo: 54 mm total (falso lumen 36 mm) Aorta descendente proximal : 55 mm total (falso lumen 46 mm) Aorta descendente media (bronquio fuente izquierdo): 53 mm total (falso lumen 32 mm). Aorta descendente distal : 53 mm total (falso lumen 37 mm). Aorta abdominal (tronco celiaco): 47 mm total (falso lumen 34 mm). Aorta abdominal (art mesenterica superior): 39 mm total (falso lumen 27 mm). Aorta abdominal (art renales): 36 mm total (falso lumen 25 mm). Aorta abdominal distal : 35 mm total (falso lumen 23 mm). Corazón de tamaño normal. No se observa derrame pericárdico. No se observa derrame pleural. Árbol traqueo-bronquial principal permeable. Pequeño nódulo pulmonar de 3 mm, en el segmento posterior del LII (imagen 141). No se observan linfonodos mediastínicos aumentados de tamaño.
Impresión: Disección Aortica tipo B de Stanford , con minimo avance retrógrado. Dilatación y trombosis parcial del falso lumen. Hipoperfusion renal derecha